Informe de TC de tórax
Descripción de hallazgos: El medio de contraste aportado por vía periférica en extremidad superior izquierda refluye ampliamente hacia la vena ácigos, e incluso opacificándose la vena cava inferior. Ambas venas subclavias se observan permeables al igual que el tronco venoso izquierdo y la vena cava superior proximal, la cual presenta un catéter de doble lumen en su interior. En la unión cavo atrial se produce estenosis significativa, cuyo lumen está ocupado completamente por el catéter, la aurícula derecha es pequeña recibiendo drenajes permeable del seno coronario y la vena cava inferior. Árbol traqueo-bronquial principal permeable. Pulmones adecuadamente insuflados, sin imágenes de condensación ni nódulos sospechosos. Múltiples imágenes pulmonares en roseta , periféricas, calcificadas de hasta 13 mm en ambos lóbulos superiores. Superficies pleurales y pericardio sin alteraciones. Corazón de tamaño normal. Grandes vasos mediastínicos de trayecto y calibre normales. Ateromatosis aórtica marginal. El tronco de la arteria pulmonar mide 23 mm. No se observan imágenes de trombosis en ramas proximales arteriales pulmonares. No se observan linfonodos mediastínicos aumentados de tamaño. Esqueleto torácico sin lesiones. Catéter de hemodiálisis yugular derecho con extremo distal en aurícula derecha.
Impresión: Estenosis significativa de la unión entre la vena cava superior y aurícula derecha, con amplio reflujo venoso a través del sistema ácigos hacia la vena cava inferior. Calcificaciones pulmonares.